TC de tórax

Hallazgos:
Árbol traqueo-bronquial principal permeable, con algunas secreciones en el lumen de la tráquea. El bronquio del segmento apical del lóbulo superior derecho nace del aspecto superior del bronquio fuente derecho. Leve dilatación de la tráquea y algunas bronquiolectasias y bronquiectasias aisladas en el lóbulo medio y lóbulo inferior derecho. Pulmones adecuadamente insuflados, sin imágenes de condensación. Imágenes aisladas de enfisema pulmonar bilaterales. Nódulo calcificado benigno en el segmento apical del lóbulo superior derecho (imagen 43). Tenues densidades nodulares centrolobulillares mal definidas periféricas en el lóbulo superior derecho, especialmente en el segmento posterior. Opacidad nodular de márgenes espiculados en el segmento lingular superior (imagen 80). Pequeños nódulos nodulares pulmonares bilaterales de hasta 4 mm (imágenes 39,40, 64, 110 y 125). Superficies pleurales y pericardio sin alteraciones Corazón de tamaño normal. Calcificación en arterias coronarias. Ateromatosis de vasos supra-aorticos. Grandes vasos mediastínicos de trayecto y calibre normales No se observan linfonodos mediastínicos aumentados de tamaño Esqueleto torácico sin lesiones traumáticas ni infiltrativas HALLAZGOS: Nódulo de lingular de aspecto sospechoso. Pequeños nódulos pulmonares bilaterales de naturaleza indeterminada. Densidades nodulares centrolobulillares en el lóbulo superior derecho, posiblemente de origen inflamatorio. Ateromatosis coronaria y vasos supraaorticos.